Informe de TC de tórax
Descripción de hallazgos: Se obtuvo representación adecuada del territorio de arteria pulmonar con inyección de contraste endovenoso, contrastando el tronco de la arteria pulmonar que es de calibre normal (2 cm.,) y las ramas intrapulmonares que son permeables, sin defectos de llene que sugieran presencia de trombo. No hay dilatación del ventrículo derecho. No observo derrame pericárdico. Derrame pleural bilateral de moderada cuantía asociado a atelectasia pasiva de segmentos basales especialmente los posteriores de ambos lóbulos inferiores. No observo neumotórax. Aumento sonal de la densidad del tejido adiposo de la región cervical baja asociado a burbujas y drenajes, representando cambios postquirúrgicos, asociado a aumento de la densidad del tejido adiposo mediastínico especialmente en la región peri-esofágica, que probablemente también represente cambios postquirúrgicos. En los cortes de abdomen superior destaca esteatosis hepática.
Impresión: Sin evidencias de tromboembolismo pulmonar actual. Cambios postquirúrgicos de la región cervical baja, incremento de la densidad del tejido adiposo mediastínicosposiblemente en ese mismo contexto. Derrame pleural bilateral moderado con atelectasia basal asociada . Esteatosis hepática.